Hallazgos: Árbol tráqueo-bronquial principal permeable. Pulmones sin imágenes de condensación. Nódulos de 3 mm en segmentos anteriores de los lóbulos superiores, sin cambios significativos respecto a estudios previos. No se observa derrame pleural. Linfonodos mediastínicos paraesofágicos bilaterales de hasta 10 mm, sin cambios. Grandes vasos mediastínicos de trayecto y calibre normales. Corazón de tamaño normal. Reservorio de quimioterapia en pared torácica anterior izquierda con extremo distal del catéter en vena cava superior. Disminución de calibre de la vena braquiocefálica izquierda en relación al trayecto del catéter.
Impresión diagnóstica: Examen sin cambios respecto a estudio previo.